INFORME DE TC DE TÓRAX
HALLAZGOS: Árbol tráqueobronquial principal permeable. Adecuada insuflación pulmonar. Opacidades en vidrio esmerilado subpleurales y peribroncovasculares, algunas nodulares, en todos los lóbulos pulmonares, mayores en el pulmón derecho, donde además de observan algunos pequeños peribronquiales. No se identifican nódulos sospechosos o focos de condensación No se observa derrame pleural ni neumotórax. Corazón de tamaño normal, no se observa derrame pericárdico. Grandes vasos mediastínicos de calibre normal. El tronco de la arteria pulmonar mide 27 mm. Linfonodos mediastínicos e hiliares, el mayor de 8 mm a nivel paratraqueal inferior derecho.
IMPRESIÓN: Múltiples opacidades en vidrio esmerilado parcheadas bilaterales compatibles con neumonia viral.